Informe de TC de tórax
Descripción de hallazgos: Tráquea y bronquios principales permeables. Parénquima pulmonar adecuadamente insuflado. Nódulo ovalado de 4 mm en el lóbulo inferior izquierdo (imagen 197). Nódulo de 4 mm en cisura izquierda (imagen 129). Estos nódulos al igual que otros más pequeños tienen características de linfonodo y ya estaban presentes en estudios previos. Corazón y vasos mediastino de calibre y trayecto normal, calcificación leve de la válvula aórtica, y la pared del arco. No se demostró alteración de pleura, ni pericardio. No hay lesiones óseas destructivas.
Impresión: No se demostró evidencia de diseminación torácica. Pequeños nódulos pulmonares de aspecto benigno. Incipiente esclerosis cálcica de la válvula aórtica, ateromatosis aórtica leve.